TOMOGRAFÍA COMPUTADA DE TÓRAX

HALLAZGOS:
Árbol traqueo-bronquial principal permeable. Extenso compromiso pulmonar bilateral tanto periférico como peribroncovascular, caracterizado por vidrio esmerilado asociado en algunas zonas a engrosamiento septal dando un patrón en “empedrado” y condensación, el vidrio esmerilado predomina en las regiones anteriores y superiores y las condensaciones hacia posterior y en las bases. Pulmones adecuadamente insuflados, sin imágenes de condensación ni nódulos. Superficies pleurales y pericardio sin alteraciones. Corazón de tamaño normal. Grandes vasos mediastínicos de trayecto y calibre normales. No se observan linfonodos mediastínicos mayores de 10 mm. Esqueleto torácico sin lesiones de aspecto agresivo. En las porciones visibles del abdomen se identifican disminución difusa de la densidad hepática.

IMPRESIÓN:
Extensa neumonía multifocal con patrón altamente sugerente de COVID 19. Esteatosis hepática.